TOMOGRAFÍA COMPUTADA DE TÓRAX

DESCRIPCIÓN DE HALLAZGOS:
Árbol tráqueo-bronquial principal permeable. Leve engrosamiento bronquial basal izquierdo, sin cambios significativos. Enfisema paraaseptal leve apical derecho. Pulmones sin imágenes de condensación. Nódulos pulmonares sólidos bilaterales menores de 5 mm, sin cambios. Atelectasias subsegmentarias en língula y lóbulo medio. No se observa derrame pleural. No se observa linfonodos mediastínicos aumentados de tamaño. Corazón de tamaño normal. Grandes vasos mediastínicos de trayecto y calibre normales. Calcificaciones parietales aórticas y coronarias.

IMPRESIÓN:
Leves cambios inflamatorios bronquiales basales izquierdos. Examen sin hallazgos sugerentes de neumonia. Nódulos pulmonares bilaterales sin cambios con respecto de examen previo.